TC de tórax

Descripción de hallazgos:
Árbol tráqueo-bronquial principal permeable. Grandes vasos mediastínicos de trayecto y calibre normal. en el origen del tronco arterial braquiocefálico se observa flap de disección que se extiende aproximadamente por un centímetro. Pulmones bien insuflados, en el LSI se observa banda atelectásica asociada a disminución de volumen pulmonar, de aspecto residual. Nódulo de 4,5 mm ubicado en segmento superior del LID sin cambios con respecto a examen previo. Se observan algunos nódulos de base pleural con calcificaciones a nivel de los segmentos superiores de ambos lóbulos inferiores. No se observa derrame pleural ni neumotórax. Linfonodos mediastínicos de características normales. Corazón de tamaño normal. Ateromatósis cálcica de la aorta. Importante disminución de las partes blandas en región pectoral bilateral.

Impresión diagnóstica:
Pequeño flap de disección en origen de tronco arterial braquiocefálico sin variación con respecto a estudio previo. Nódulo pulmonar derecho de naturaleza indeterminada, sin cambios actuales.